TOMOGRAFÍA COMPUTADA DE TÓRAX
DESCRIPCIÓN DE HALLAZGOS: Tráquea y bronquios principales permeables. Aorta ascendente discretamente dilatada , mide 39 mm de diámetro. Placa calcificada aislada en el arco aórtico. No se observan placas calcificadas en la aorta ascendente. Corazón de tamaño normal. Pericardio fino. No se observa linfonodos mediastínicos aumentados de tamaño. Calcificaciones en territorio de arterias coronarias. Insuflación pulmonar adecuada. No se observan nódulos pulmonares sospechosos.
IMPRESIÓN: Ateromatosis calcica aortica y coronaria. Leve dilatación de aorta ascendente.